Descripción de hallazgos: Se logra adecuado contraste a nivel de arteria pulmonar y ramas segmentarias. No se observan defectos de llene sugerentes de trombos. Arteria pulmonar a nivel de la bifurcación de calibre normal, mide 22 mm. Cámaras cardiacas de tamaño normal, sin desviación de septo y con relación VD/VI menor a 1. Árbol tráqueo-bronquial principal permeable. Grandes vasos mediastínicos de calibre normal. Aorta elongada con calcificaciones parietales. Pulmones bien insuflados, sin imágenes de condensación ni nódulos. Áreas basales en vidrio esmerilado compatible con fenómenos hipoventilatorios. No se observa derrame pleural. No se observa linfonodos mediastínicos aumentados de tamaño. Cambios degenerativos de columna dorsal. Deformidad cóncava en relación a la plataforma inferior de la 11 vertebra torácica y plataforma superior de la 12.
Impresión: Examen negativo para tromboembolismo pulmonar. Signos sugerente de fractura por aplastamiento en la 11-12 vertebra dorsal. Ateromatosis aortica.